Informe de TC de tórax
Hallazgos: Árbol tráqueo-bronquial principal permeable. Grandes vasos mediastínicos de trayecto y calibre normales. Calcificaciones parietales de aorta y de arterias coronarias. Pulmones bien insuflados. Bandas atelectasicas subsegmentarias bibasales. Nódulo calcificado en segmento basal anterior derecho ,de aspecto benigno . No se observa derrame pleural. Linfonodos mediastínicos de tamaño normal. Corazón de tamaño normal. Pequeño derrame pericardico. Quistes renales. Quiste hepatico de 16 mm en segmento VIII.
Impresión: Examen negativo para diseminacion secundaria. Ateroesclerosis aortica y coronaria. Quistes simples hepatico y renales.